TOMOGRAFÍA COMPUTADA DE TÓRAX
DESCRIPCIÓN DE HALLAZGOS: Árbol tráqueo-bronquial principal permeable. Grandes vasos mediastínicos de trayecto y calibre normal. Pulmones bien insuflados, sin sombras de condensación. En el lóbulo inferior derecho, se identifican dos nódulos no calcificados, de 2 y 4 mm de diámetro. En el lóbulo inferior izquierdo se identifica al menos 8 nódulos no calcificados, el mayor de aproximadamente 5 mm adyacente a la cisura pleural. No se observa derrame pleural. No se observa linfonodos mediastínicos aumentados de tamaño. Cámaras cardiacas de tamaño dentro de rangos normales. Hemangioma en el cuerpo vertebral L1.
IMPRESIÓN DIAGNÓSTICA: Pequeños nódulos pulmonares de naturaleza indeterminada.